HALLAZGOS:
Vía aérea principal permeable. Tubo traqueal con extremo en bronquio fuente derecho. Pulmones poco insuflados. Condensación y atelectasia parcial de los lóbulos inferiores, con mayor compromiso a izquierda. Tenues opacidades en vidrio esmerilado pulmonares bilaterales, de distribución central. Leve engrosamiento del intersticio axial bilateral. Pequeños nódulos pulmonares de 2 mm en segmentos apicoposterior del lóbulo superior izquierdo y lateral del lóbulo medio. Nódulo pulmonar en vidrio esmerilado de 4 mm en segmento anterior del lóbulo superior derecho. Mínimo enfisema pulmonar centrolobulillar. Derrame pleural laminar a derecha y leve a izquierda. No se observa neumotórax. Grandes vasos mediastínicos de calibre conservado. Corazón de tamaño conservado. Calcificaciones en arterias coronarias. Linfonodos mediastínicos de tamaño normal. Leve enfisema de las partes blandas de la región anterior del tórax, especialmente a izquierda, adyacente a la vena subclavia.

IMPRESIÓN DIAGNÓSTICA:
Condensación y atelectasia parcial de los lóbulos inferiores, mayor a izquierda. Derrame pleural leve a izquierda y laminar a derecha. Pequeños nódulos pulmonares bilaterales de naturaleza indeterminada. Algunos signos de edema intersticial pulmonar bilateral. Intubación monobronquial derecha. Ateromatosis de arterias coronarias,